Descripción de hallazgos: Árbol traqueobronquial principal permeable. Escasas secreciones en tráquea distal y bronquio fuente derecho. Nódulos pulmonares sólidos bilaterales, el mayor de 12 mm en el segmento anterior del LSD, todos sin cambios significativos con respecto a examen previo. No han aparecido nuevos nódulos. Leve enfisema centrolobulillar, sin cambios. Superficies pleurales y pericardio sin alteraciones. Corazón de tamaño mormal. Calcificaciones coronarias. Grandes vasos mediastínicos de calibre y trayecto normales. Ateromatosis cálcica aórtica. Calcificaciones en válvula aórtica y mitral. Adenopatías mediastínicas paratraqueales inferiores izquierdas y periesofágicas sin cambios. Tiroides aumentada de tamaño, con múltiples nódulos, sin cambios. En el extremo proximal de la prótesis esofágica se identifica un engrosamiento parietal concéntrico esofágico, con lumen filiforme, observándose un punto con ausencia de lumen visible, no presente en examen previo. No se observan lesiones traumáticas ni destructivas en el esqueleto toráxico.
Impresión: Mayor engrosamiento parietal esofágico supraprotésico. Control de nódulos pulmonares, estables en número y tamaño con respecto a estudio previo.